TC de tórax
Descripción de hallazgos: Tráquea y bronquios principales permeables. Campos pulmonares sin imágenes de condensación. No se identifican nódulos sospechosos. No hay derrame pleural ni pericárdico. En el mediastino no se aprecian linfonodos aumentados de tamaño. Corazón de tamaño normal. En la estructura ósea no se demostró lesiones sospechosas. Catéter reservorio de quimioterapia con su extremo insinuado en la vena cava superior. Disminución de calibre de las venas braquicefálica y yugular interna a izquierda, con presencia de circulación colateral mas prominente a través de las venas pericardiofrénica, ácigos y hemiacigos. Pequeño nódulo hipodenso tiroideo izquierdo.
Impresión: Sin evidencias de compromiso secundario en el tórax. Signos de trombosis venosa crónica braquiocefalica y yugular izquierda.